Informe de TC de tórax

Hallazgos:
Examen limitado por artefacto de movimiento respiratorio. Tráquea y bronquios fuentes permeables, con algunas imágenes de secreciones en el lumen de la tráquea. Traqueostomía impresiona bien situada. Focos de condensación y atelectasia que comprometen gran parte de los lóbulos inferiores y los segmentos posteriores de los lóbulos superiores. Algunas áreas de relleno alveolar nodulares en lóbulo superior derecho y língula. Engrosamiento septal pulmonar bilateral, asociado a tenues opacidades vidrio esmerilado y leve engrosamiento del intersticio axial. Moderado derrame pleural bilateral. No se observa neumotórax. Aorta torácica y tronco de la arteria pulmonar de calibre normal. Defecto de llene periférico en la vena yugular interna izquierda. Algunas burbujas de gas en el aspecto medial de los vasos cervicales derechos. Corazón de tamaño conservado. Linfonodos paratraqueales inferiores izquierdos, subcarinales y paracardíacos derechos de hasta 12 mm. Sonda enteral con extremo infradiafragmático.

Impresión diagnóstica:
Condensación y atelectasia de los lóbulos inferiores y parte de los lóbulos superiores. Áreas de relleno alveolar en lóbulo medio y língula. Signos de edema intersticial pulmonar. Moderado derrame pleural bilateral. Linfonodos mediastínicos levemente aumentados de tamaño. Trombosis de vena yugular interna izquierda de aspecto reciente.